TC DE TÓRAX
DESCRIPCIÓN DE HALLAZGOS: Árbol traqueo- bronquial principal permeable. No se observa focos de condensación ni nódulos sospechosos. Atelectasias lineales subsegmentarias en los lóbulos inferiores. Leve dilatación bronquial y banda lineal parenquimatosa en el lóbulo superior izquierdo, de aspecto residual. Imagen quística de 27 mm en el lóbulo inferior derecho, inespecífica. Superficies pleurales y pericardio sin alteraciones. Corazón levemente aumentado de tamaño, a expensas de crecimiento de las aurículas. Grandes vasos mediastínicos de trayecto y calibre normales. Ateromatosis cálcica de la aorta y de troncos supraaórticos. No se observa linfonodos mediastínicos aumentados de tamaño. Esqueleto torácico sin lesiones traumáticas ni destructivas.
IMPRESIÓN DIAGNÓSTICA: Cardiomegalia. Ateromatosis cálcica aórtica y de vasos supraaórticos.